TC DE TÓRAX
HALLAZGOS: Examen técnicamente adecuado, con buena opacificación de la arteria pulmonar y sus ramas. No se observa defectos de llene del árbol arterial pulmonar compatible con trombos. Destaca estenosis del origen de la rama lingular de la arteria pulmonar, hacia distal los vasos son de calibre normal. Tronco de la arteria pulmonar mide 28 mm. Corazón tamaño conservado, con relación VD/VI menor a 1. Calcificaciones de las arterias coronarias. Grandes vasos mediastínicos de trayecto y calibre habituales. Placas de ateroma calcificadas parietales del arco aórtico, aorta ascendente y vasos supraaórticos. No se observa adenopatías mediastínicas, hiliares ni axilares. No se observa derrame pleural. Pericardio fino. Árbol traqueo bronquial principal permeable. Leve dilatación de la tráquea de hasta 26 mm en su diámetro anteroposterior, con algunos divertículos traqueales. No se observa imágenes de condensación ni nódulos sospechosos.. Atelectasias subsegmentarias mediales en el lóbulo medio, língula y basal posterior del lóbulo inferior derecho. No se observa lesiones óseas traumáticas ni infiltrativas. Hernia de Bochdalek derecha con contenido adiposo.
IMPRESIÓN: Examen sin evidencias de TEP. Ateromatosis aortocoronaria.